DESCRIPCIÓN DE HALLAZGOS: Tráquea y bronquios fuentes permeables. Focos de condensación mal delimitados el ápex izquierdo, de leve menor extensión. No se identifican nuevos focos de condensación en este estudio. Atelectasia completa del LII y parcial del LID, con oclusión de los bronquios para ambos lóbulos inferiores. Enfisema pulmonar paraseptal y centrolobulillar leve. Derrame pleural bilateral moderado, de leve mayor cuantía. Persisten contornos convexos a izquierda. Grandes vasos mediastínicos de calibre conservado. Calcificaciones parietales aórticas, en los troncos supraaórticos y vasos coronarios. El resto del examen no presenta cambios significativos que consignar.
IMPRESIÓN: Focos de condensación en ápex izquierdo, de leve menor extensión. Moderado derrame pleural bilateral, de leve mayor cuantía. Persisten signos de loculación a izquierda.